TC de tórax

Descripción de hallazgos:
Vía aérea central principal permeable. Numerosas opacidades en vidrio esmerilado en todos los lóbulos pulmonares, de localización predominante periférica subpleural y algunas peribronquiales, siendo mayor el compromiso hacia en los lóbulos inferiores. Corazón de tamaño normal. Calcificaciones en vasos coronarios. Aorta torácica ascendente aumentada de calibre donde alcanza los 44 mm de diámetro, con tenues calcificaciones en el arco. El resto de los segmentos torácicos de calibre conservado. Tronco de la arteria pulmonar de calibre normal. Superficies pleurales y pericardio sin alteraciones. Linfonodos mediastínicos menores de 10 mm. Sin lesiones agresivas evidentes en esqueleto torácico. Pequeña hernia hiatal por deslizamiento. Cálculo calcificado intravesicular, en el bacinete.

Impresión:
Hallazgos altamente sugerentes de neumonía covid 19. Ateromatosis aortocoronaria y leve dilatación de la aorta ascendente. Hernia hiatal. Colecistolitiasis